TC de tórax

Hallazgos:
Examen limitado por artefacto de movimiento respiratorio y estudio en espiración. Tráquea y bronquios principales permeables. Imagen nodular en el lumen del bronquio lobar inferior izquierdo. Atelectasia parcial de los lóbulos inferiores. Pequeños focos de relleno alveolar periféricos en lóbulo superior izquierdo y lóbulo medio. Leve derrame pleural bilateral. No se observa neumotórax. Aorta torácica permeable, elongada y con algunas placas de ateroma parcialmente calcificadas parietales. El tronco de la arteria pulmonar mide 34 mm. Dilatación y defecto de llene endoluminal en rama arterial pulmonar en el segmento lateral del lóbulo medio, sugerente de trombo. Corazón aumentado de tamaño, con crecimiento de cavidades derechas. Leve cantidad de líquido pericárdico. Linfonodos mediastínicos de tamaño normal. Pequeña hernia hiatal por deslizamiento. Catéter venoso yugular izquierdo con extremo en tronco venoso braquiocefálico izquierdo.

Impresión:
Pequeños focos de relleno alveolar en lóbulo superior izquierdo y lóbulo medio, posiblemente de naturaleza inflamatoria- infecciosa. Atelectasia parcial de los lóbulos inferiores y leve derrame pleural bilateral. Imagen sugerente de tromboembolismo pulmonar segmentario derecho. Cardiomegalia con crecimiento de cavidades derechas. Dilatación del tronco de la arteria pulmonar, hallazgo que puede traducir hipertensión pulmonar. Nódulo endobronquial lobar inferior izquierdo, que pudiera corresponder a secreciones. Ateromatosis cálcica aórtica.